TOMOGRAFÍA COMPUTADA DE TÓRAX

DESCRIPCIÓN DE HALLAZGOS:
Árbol traqueo-bronquial principal permeable. Bronquiectasias cilíndricas en lóbulo medio y lóbulos inferiores. No se observa imágenes de condensación. Nódulos sólidos de 3 mm en los segmentos apical del lóbulo superior derecho (imagen 63) y apical de lóbulo superior izquierdo (Imagen 76). Superficies pleurales y pericardio sin alteraciones. Corazón de tamaño normal. Grandes vasos mediastínicos de trayecto y calibre normales. Ateromatosis aórtica y de vasos supraaórticos. No se observa linfonodos mediastínicos aumentados de tamaño. Esqueleto torácico sin lesiones traumáticas ni infiltrativas evidentes.

IMPRESIÓN:
Pequeños nódulos pulmonares bilaterales, de carácter indeterminado. Bronquiectasias bilaterales. Ateromatosis cálcica aortica.